INFORME DE TC DE TÓRAX
DESCRIPCIÓN DE HALLAZGOS: Vía aérea principal permeable. Pulmones sin imágenes de condensación ni nódulos. Cambios de aspecto secuelar actínico apicales en el pulmón izquierdo. Irregularidad la superficie pleural de los lóbulos superiores, inespecífica. Corazón de tamaño normal. Pericardio sin alteraciones. Grandes vasos mediastínicos de trayecto y calibre normales. No se observa linfonodos mediastínicos aumentados de tamaño. Hernia hiatal por deslizamiento. Cambios postquirúrgicos cervicales izquierdos. Lóbulo tiroideo izquierdo pequeño. Persiste el colapso de la vena yugular interna izquierda. Esqueleto torácico sin lesiones traumáticas ni infiltrativas evidentes.
IMPRESIÓN DIAGNÓSTICA: Examen sin signos de diseminación intratorácica de su primario conocido. Cambios posttratamiento cervicales y pleuropulmonares apicales izquierdos. Hernia hiatal por deslizamiento.